Hallazgos:
Tráquea y bronquios permeables, de calibre normal. Linfonodo en la cisura mayor izquierda de 4 mm. Pequeño nódulo subpleural basal izquierdo de 3 mm. No se observan otros nódulos. No se observan focos de condensación. Grandes vasos de configuración y calibre conservado. Corazón de tamaño normal. Linfonodos mediastínicos sin alteraciones. Masa de partes blandas escapular izquierda concordante con el diagnóstico de referencia.

Impresión:
Pequeño nódulo pulmonar subpleural basal izquierdo de naturaleza indeterminada.